Hallazgos: Examen técnicamente adecuado, con buena opacificación de la arteria pulmonar y sus ramas. Defectos de llene de ramas de la arteria pulmonar para los segmentos basal lateral izquierdo y basal posterior derecho que determinan leve dilatación los vasos. También se observa otro posible defecto de llene en ramas subsegmentarias del segmento basal posterior izquierdo. Asocia la presencia de condensaciones en lóbulo inferior izquierdo, en foco de condensación del segmento basal lateral presenta morfología cuneiforme y base pleural. Atelectasia subsegmentaria basal derecha, con opacidades de relleno alveolar adyacentes. Tronco de la arteria pulmonar de 23 mm de diámetro. Cámaras cardiacas de tamaño conservado, con relación VD/VI < 1. Calcificaciones en vasos coronarios. Leve cantidad líquido pericárdico. Grandes vasos mediastínicos de trayecto y calibre conservados. Placas ateromatosas calcificadas aórticas en arco y porción descendente y de vasos supraaórticos. No se observan linfonodos mediastínicos aumentados de tamaño. Árbol traqueobronquial principal permeable. No se observan nódulos pulmonares mayores de 5 mm. Derrame pleural bilateral leve, mayor a izquierda. No se aprecia lesiones óseas traumáticas ni destructivas. Cambios degenerativos de la columna dorsal.
Impresión diagnóstica: Tromboembolismo pulmonar segmentario bilateral de aspecto reciente, sin signos de sobrecarga ventricular derecha. Asocia la presencia de un foco de condensación en el lóbulo inferior izquierdo sugerente de infarto pulmonar. Leve derrame pleural bilateral y pericárdico. Ateromatosis aortocoronaria y de vasos supraaórticos.